Antecedentes: Sarcoma brazo izquierdo. Hallazgos Examen técnicamente limitado por artefacto de movimiento respiratorio. Árbol traqueobronquial principal permeable. No se observan focos de condensación ni nódulos mayores a 6 mm No se identifica derrame pleural ni pericárdico. Corazón de tamaño normal. Grandes vasos mediastínicos de calibre y trayecto normales. No se observa linfonodos estribo aumentado de tamaño. Esqueleto torácico sin lesiones destructivas. Linfonodo axilar izquierdo prominentes, asimétricos con el lado contralateral. Prominente osteofito costo vertebral derecho de C7 - C8.
Impresión: Llinfonodos axilares izquierdos levemente aumentados de tamaño.